HALLAZGOS: Árbol traqueo-bronquial principal permeable. Atelectasias subsegmentarias del lóbulo medio y língula inferior. No se identifica imágenes de condensación ni nódulos mayores de 5 mm. Superficies pleurales y pericardio sin alteraciones. Corazón de tamaño normal. Grandes vasos mediastínicos de trayecto y calibre normales. No se observa linfonodos mediastínicos aumentados de tamaño. Esqueleto torácico sin lesiones. Glándula tiroides heterogénea.
IMPRESIÓN: Examen sin evidencias de diseminación en el tórax de su enfermedad de base.